INFORME DE TC DE TÓRAX

DESCRIPCIÓN DE HALLAZGOS:
Árbol tráqueo-bronquial principal permeable. Grandes vasos mediastínicos de trayecto y calibre normal. Nódulo de 4 mm en el segmento apicoposterior en el lobulo superior izquierdo. Nodulo de 5 mm en el segmento medial del lobulo medio, con calcificación central. Escasas imágenes de enfisema centrolobulillar. Densidades reticulares intralobulillares perifericas en ambos lobulos inferiores, que corresponden a cambios acordes a la edad del paciente. No se observa derrame pleural. No se observa linfonodos mediastínicos mayores de 1 cm de diámetro. Corazón de tamaño normal.

IMPRESIÓN DIAGNÓSTICA:
Pequeño nódulo pulmonar de naturaleza indeterminada. Nodulo parcialmente calcificado, de aspecto benigno. Escaso enfisema pulmonar.